TOMOGRAFÍA COMPUTADA DE TÓRAX

HALLAZGOS:
Al comparar con el examen previo la extensión del compromiso pulmonar secundario se mantiene, aumentando levemente las imágenes de fibrosis dado por la presencia de bronquiectasias por tracción con disminución leve de las opacidades de relleno alveolar (neumonia organizada). No se observan nódulos. No se observa derrame pleural. Corazón y grandes vasos sin cambios. Persiste en aumento de calibre de la arteria pulmonar. Linfonodos mediastínicos levemente aumentados de tamaño, sin cambios.